Hallazgos:
Vía aérea central permeable, abundantes secreciones en el bronquio fuente izquierdo. Tubo traqueal bien posicionado, a 38 mm de la carina. Han disminuido de tamaño los focos de condensación de los lóbulos superiores e inferiores y las atelectasias de los lóbulos inferiores. Leve derrame pleural bilateral, loculado, con engrosamiento pleural y burbujas de gas, de menor cuantía; se han retirado los drenajes pleurales. Corazón y vasos del mediastino sin cambios. Posible trombo excéntrico no oclusivo en la vena yugular interna derecha. Menor tamaño de las adenopatías mediastínicas. No se observa colecciones mediastínicas delimitadas ni neumomediastino. Catéter epicutáneo derecho con extremo en la unión cavoatrial. Fractura desplazada del 5to arco costal derecho. Resto sin nuevos hallazgos de relevancia.